Informe de TC de tórax
Hallazgos: Adecuado contraste de la arteria pulmonar y sus ramas, no se observa defectos de llene sugerentes de trombos. Tronco arterial pulmonar de calibre normal. Cámaras cardíacas de tamaño conservado, no se observa derrame pericárdico. Aorta torácica de calibre normal, con placas de ateroma parietales calcificadas, así como en los troncos supraaórticos. Linfonodos mediastínicos derechos de hasta 9 mm. Adenopatías hiliares derechas de hasta 11 mm. Derrame pleural laminar derecho. Vía aérea principal permeable. Leve engrosamiento del intersticio axial y periférico. Algunas opacidades alveolares nodulares confluentes en el segmento superior del lóbulo inferior derecho y opacidades en vidrio esmerilado peribroncovasculares escasas en el lóbulo superior derecho. Sin lesiones óseas de carácter agresivo.
Impresión: Sin evidencias de tromboembolismo pulmonar. Ateromatosis aórtica. Adenopatías hiliares derechas. Derrame pleural laminar derecho. Opacidades de relleno alveolar en el lóbulo inferior derecho, que pueden ser de origen inflamatorio.